TC de tórax
Descripción de hallazgos: Árbol tráqueo bronquial principal permeable. No se identifican focos de condensación. No se observa nódulos sospechosos. Superficies pleurales y pericardio sin alteraciones. Corazón de tamaño normal. Grandes vasos mediastínicos de calibre y trayecto habituales. No se identifican linfonodos mediastínicos aumentados de tamaño. Esqueleto torácico sin lesiones infiltrativas.
Impresión diagnóstica: Examen sin hallazgos de significado patológico.